Descripción de hallazgos: Examen técnicamente adecuado, con buena opacificación de la arteria pulmonar y sus ramas. No se observan defectos de llene en el árbol arterial pulmonar compatibles con trombos. Tronco de la arteria pulmonar mide 31 mm de diámetro. Cámaras cardiacas de tamaño conservado, con relación VD/VI < 1. Calcificaciones coronarias. Grandes vasos mediastínicos sin alteraciones. Ateromatosis mixta de la aorta y vasos supraaórticos. Sendos catéteres venosos epicutáneos con extremos distales en VCS y yugular derecho con extremo distal en AD. No se observan linfonodos mediastínicos aumentados de tamaño. Sonda enteral con extremo distal en cuerpo gástrico. Ha aparecido leve derrame pleural derecho y laminar izquierdo. Engrosamiento pleural izquierdo asociado a gruesas calcificaciones sin cambios. Árbol traqueo-bronquial principal permeable. Cánula traqueal con extremo distal a 42 mm de la carina. Menor extensión de las opacidades en vidrio esmerilado y aparición de pequeñas condensaciones de predominio periférico en todos los lóbulos, asociadas a dilataciones bronquiales y bronquiolares y leve retracción de las cisuras. Enfisema pulmonar estable. Resto sin cambios.
Impresión: Sin evidencia de tromboembolismo pulmonar. Leve dilatación del tronco de la arteria pulmonar. Ha aparecido leve derrame pleural derecho y laminar izquierdo. Menor extensión de las opacidades en vidrio esmerilado y predominio de pequeñas condensaciones periféricas con signos de organización. Resto sin cambios significativos.